Tomografía computada de tórax
Descripción de hallazgos: Arbol tráqueo bronquial principal permeable, de calibre conservado. Opacidades reticulares basales periféricas en el segmento basal posterior del lóbulo inferior izquierdo, con bronquiectasias por tracción. No se observan imágenes de condensación. Pequeño nódulo subsólido de 4 mm, en el segmento basal medial del lóbulo inferior derecho (imagen 227) Imagen lineal radiodensa, subpleural en el segmento basal anterior del lóbulo inferior derecho, que pudiera ser de origen cicatricial. Pericardio sin alteraciones. Corazón de tamaño normal. Grandes vasos mediastínicos de trayecto y calibre conservado. No se observa linfonodos mediastínicos mayores de 10 mm. Esqueleto torácico sin lesiones traumáticas ni destructivas evidentes.
Impresión diagnóstica: Pequeño nódulo subsólido de 4 mm de aspecto indeterminado. Opacidades reticulares periféricas del segmento basal posterior del lóbulo inferior izquierdo, con aspecto de un área de fibrosis focal.